Hallazgos:
Mínima calcificación del anillo mitral, la medición del calcio de la válvula mitral es de 2,2 UA. Tráquea y bronquios principales permeables. No se observa imágenes de condensación ni nódulos sospechosos. Grandes vasos mediastínicos de calibre normal. Pequeña placa ateromatosa calcificada en arteria subclavia derecha. No se observa placas calcificadas en la raíz aórtica ni en la aorta ascendente. El tronco de la arteria pulmonar mide 21 mm. Corazón aumentado de tamaño a expensas de las aurículas. En esqueleto torácico visible no se identifica lesiones de aspecto destructivo.

Impresión:
Cardiomegalia. Leve calcificación en el anillo mitral. Mínima ateromatosis cálcica de la arteria subclavia izquierda.